TC de tórax

Descripción de hallazgos:
Tubo endotraqueal a 59 mm de la carina. Algunas secreciones traqueales, resto de la vía del árbol tráqueo-bronquial principal permeable. Extensa atelectasia pasiva de segmentos basales de ambos lóbulos inferiores, con bronquios permeables, asociada a derrame pleural bilateral mayor a derecha. Corazón de tamaño normal. Leve derrame pericárdico. Tronco de la arteria pulmonar de calibre normal, mide 26 mm de diámetro. Grandes vasos mediastínicos de trayecto y calibre normales. Tiroides de aspecto normal. Esqueleto torácico sin lesiones infiltrativas ni traumáticas. Catéter venoso yugular izquierdo con su extremo distal en vena cava superior. Sonda enteral avanzada a abdomen. Las imágenes de abdomen superior muestran y excreción de contraste por vía biliar, y nefrograma persistente.

Impresión:
Derrame pleural bilateral mayor a derecha con atelectasias pasivas asociadas. Leve derrame pericárdico.